Hallazgos:
Vía aérea central permeable. Pulmones adecuadamente insuflados, sin imágenes de condensación. Las superficies de la pleura, y el pericardio no muestran alteraciones. El corazón y grandes vasos mediastino son de calibre y trayecto normal, calcificación ateromatosa de la aorta a nivel del cayado y las coronarias. No hay derrame pleural ni pericárdico. Persisten pequeños linfonodos epipericárdicos derechos no confluentes que no han variado su tamaño. No se observan adenopatías mediastínicas. No se identifica lesión ósea destructiva. Cambios degenerativos en columna dorsal.

Impresión:
Sin evidencia de diseminación torácica. Ateromatosis aortocoronaria.